Informe de TC de tórax
Hallazgos: Tráquea y bronquios principales permeables, de calibre normal. Pulmones adecuadamente insuflados. Tenues focos en vidrio esmerilado en ambos lóbulos superiores y en segmento anteromedial bilateral del lóbulo inferior izquierdo. Atelectasias subsegmentarias de ambos lóbulos inferiores. Como variante del segmento apical del lóbulo superior derecho se proyecta por sobre la clavícula (a nivel C7 - T1.) No se observan focos de condensación, derrame pleural ni neumotórax. Nódulo sólido de 4 mm en la unión entre el segmento basal lateral y basal anteromedial del lóbulo inferior del pulmón izquierdo, de naturaleza indeterminada. No se observa linfonodos mediastínicos mayores de 10 mm. Corazón de tamaño normal. Sin derrame pericárdico. Grandes vasos mediastínicos de trayecto y calibre normal. Pequeñas placas calcificadas en arco aórtico. Esqueleto torácico sin lesiones infiltrativas ni traumáticas recientes evidentes. Cambios degenerativos multisegmentarios.
Impresión: Tenues focos en vidrio esmerilado en lóbulos superiores e inferior izquierdo que podrían tener origen inflamatorio infeccioso. Considerar Covid dentro del diagnóstico diferencial. Nódulo pulmonar basal del lóbulo inferior izquierdo de naturaleza indeterminada. Ateromatosis aórtica.